TC DE TÓRAX

DESCRIPCIÓN DE HALLAZGOS:
Árbol traqueo bronquial principal permeable. En el lóbulo superior izquierdo se identifica hacia su aspecto segmentario posterior y lingular zona de aumento de la densidad caracterizada por focos en vidrio esmerilado con engrosamiento de los septos interlobulillares y focos de condensación. No se observan otros focos de condensación. No se observan nódulos pulmonares sospechosos. Superficies pleurales y pericárdicas sin alteraciones. Grandes vasos mediastínicos de trayecto y calibre conservado. Linfonodos mediastínicos levemente aumentados de tamaño. Adenopatía hiliar izquierda de hasta 11 mm. Esqueleto torácico sin lesiones traumáticas ni destructivas evidentes. Hígado de tamaño normal, con bordes nodulares y parénquima heterogéneo.

IMPRESIÓN:
Los hallazgos descritos son compatibles con neumonia izquierda. Otros diagnósticos diferenciales a considerar que parecen menos probable son hemorragia alveolar y neoplasia. Signos de daño hepático crónico.